TC DE TÓRAX
HALLAZGOS: Pequeño foco nodular de condensación y opacidades en vidrio esmerilado peribroncovasculares mal definidas en segmentos posterior y apical del lóbulo superior derecho. En el segmento lateral del lóbulo inferior derecho se aprecian una opacidades mal definidas en vidrio esmerilado. Derrame pleural bilateral, leve a derecha y moderado a izquierdo. Atelectasias lobar inferior izquierda y segmentaria basal posterior derecha. Corazón de tamaño normal. No se observa derrame pericárdico. Grandes vasos mediastínicos de calibre y trayecto normal. Vía venosa central yugular izquierda, con extremo distal en atrio derecho. No se observan linfonodos aumentados de tamaño. Esqueleto torácico sin lesiones traumáticas ni estructuras. Sonda de alimentación en posición infradiafragmática.
IMPRESIÓN DIAGNÓSTICA: Pequeño foco de condensación y opacidades vidrio esmerilado en lóbulo superior derecho de posible origen inflamatorio infeccioso. Derrame pleural moderado izquierdo y leve derecho.